TC de tórax

Hallazgos:
Vía aérea principal permeable. Persisten pequeñas impactaciones mucosas en la vía periférica del segmento basal posterior izquierdo. No se observan imágenes de condensación. Pequeños nódulos calcificados derechos, sin variaciones. El nódulo subpleural del segmento basal posterior del lóbulo inferior derecho, de 5 mm, sin cambios. (imagen 247). Los restantes nódulos, en particular los descritos anteriormente en los segmentos anterior del lóbulo superior derecho de 3 mm (imagen 144) y otros dos pequeños nódulos del lóbulo superior izquierdo de 2 mm (imágenes 114 y 138) no muestran cambios. No han aparecido nuevos nódulos. Pericardio sin alteraciones No se observa derrame pleural. Corazón de tamaño normal. Calcificaciones coronarias. Grandes vasos mediastínicos permeables y de calibre conservado. Placas de ateroma calcificadas parietales aórticas. Reservorio en pared torácica izquierda con catéter con extremo distal insinuado en vena cava superior. No se identifica adenopatías mediastínicas. Esqueleto torácico sin lesiones de aspecto agresivo.

Impresión:
Control de nódulos pulmonares, con estabilidad de su tamaño. Resto del examen sin cambios.